Descripción de hallazgos:
Árbol tráqueo-bronquial permeable. Pulmones adecuadamente insuflados sin imágenes de condensación ni nódulos sospechosos. Superficies pleurales y pericardio sin alteraciones. Corazón de tamaño normal. Grandes vasos mediastínicos de trayecto y calibre normales. Ya no se observan adenopatías retrocrurales, actualmente corresponden a linfonodos de tamaño habitual. Esqueleto torácico sin lesiones traumáticas ni infiltrativas evidentes.

Impresión diagnóstica:
Sin evidencia de adenopatías torácicas.